Hallazgos: Árbol tráqueo-bronquial principal permeable. Grandes vasos mediastínicos de trayecto y calibre normal. Pulmones bien insuflados. Persisten los múltiples nódulos y focos confluentes en vidrio esmerilado, bilateral con leve menor densidad, sin embargo algunos han aumentado de tamaño. Por ejemplo un foco inferior derecho que medía 3.3 cm actualmente mide 3.8 cm, otro en el segmento anteromedial que medía 3.3 actualmente mide 4.0 cm No se observa derrame pleural. No se observa linfonodos mediastínicos aumentados de tamaño. Corazón de tamaño normal.
Impresión: Leve aumento del compromiso pulmonar al comparar con estudio previo.